INFORME DE TC DE TÓRAX

ANTECEDENTES:
Neumonía. Observación absceso pulmonar.

HALLAZGOS:
Múltiples opacidades nodulares centrolobulillares bilaterales, algunas muestran patrón tipo árbol en brote y otras cavitación central. También se aprecian numerosos focos de relleno alveolar bilaterales y condensaciones hacia ambas bases pulmonares. Foco de condensación excavado con nivel hidroaéreo, en el segmento basal posterior del lóbulo inferior izquierdo, que mide aproximadamente 47 mm de diámetro mayor, marginado parcialmente por áreas de condensación y con algunos bronquios que parecen contactar la lesión. También existe otra lesión cavitada en el mismo segmento que mide 20 mm, que no presenta nivel hidroaéreo. Disminución de volumen de ambos lóbulos superiores. Engrosamiento pleuroparenquimatoso biapical y bandas parenquimatosas retractiles, posiblemente cicatriciales. Bulas bilaterales, mayores en lóbulo superior izquierdo izquierdo, donde miden hasta 29 mm. Secreciones mucosas en tráquea y en bronquios fuente izquierdo y segmentarios del lóbulo inferior izquierdo, algunos de últimos ocupados completamente por contenido hipodenso. Corazón de tamaño normal. Pericardio sin alteraciones. Derrame pleural bilateral laminar. Grandes vasos mediastínicos permeables de calibre conservado. Calcificaciones parietales en arteria subclavias y arco aórtico. Adenopatías hiliares bilaterales de hasta 12 mm. Pequeña adenopatías cervicales bajas derechas. Esqueleto torácico sin lesiones agresivas evidentes.

IMPRESIÓN:
Numerosos nódulos centrolobulillares con algunos cavitados e imágenes de relleno alveolar multifocales y condensaciones bibasales de aspecto infeccioso inflamatorio. Considerar infección por micobacteria o germen atípico. Foco de neumonía necrotizante lobar inferior izquierdo y contenido endobronquial en segmentos basales ¿aspiración? Derrame pleural laminar bilateral. Ateromatosis aórtica y de vasos supraaórticos. Bulas y cambios cicatriciales en ambos ápices pulmonares.